Informe de TC de tórax
Hallazgos: Vía aérea principal permeable. No se observa focos de condensación ni nódulos pulmonares mayores de 4 mm. Foco en vidrio esmerilado de predominio peribroncovascular en el segmento anterior del lóbulo superior derecho, asociado a algunos signos de disminución de volumen de dicho lóbulo. No se observa signos de enfermedad pulmonar difusa. No se observa derrame pleural. Grandes vasos mediastínicos de trayecto y calibre conservados. Corazón de tamaño normal. Algunos linfonodos mediastínicos y axilares bilaterales, todos menores de 10 mm. Esqueleto torácico sin lesiones destructivas. Disminución de la densidad sanguínea, sugerente de anemia.
Impresión diagnóstica: Foco en vidrio esmerilado en el lóbulo superior derecho, que pudiera ser de origen inflamatorio.